Informe de TC de tórax
Descripción de hallazgos: Árbol traqueo-bronquial principal permeable. No observo imágenes de condensación ni nódulos mayores de 5 mm. Superficies pleurales y pericardio sin alteraciones. Corazón de tamaño normal. Grandes vasos mediastínicos de trayecto y calibre conservado. El tronco de la arteria pulmonar mide 27 mm. Mínima ateromatosis del arco aórtico. No se observa linfonodos mediastínicos aumentados de tamaño. Esqueleto torácico sin lesiones de aspecto agresivo. Focos de adelgazamiento del parénquima renal bilateral de aspecto cicatricial. Calcificación puntiforme en el seno renal izquierdo, puede corresponder a cálculo.
Impresión diagnóstica: Sin hallazgos significativos.